TOMOGRAFÍA COMPUTADA DE TÓRAX

HALLAZGOS:
Árbol traqueo-bronquial principal permeable. Pulmones adecuadamente insuflados, sin imágenes de vidrio esmerilado, condensación ni nódulos sospechosos. Superficies pleurales y pericardio sin alteraciones. Corazón de tamaño normal. Calcificación leve del plano valvular aórtico y severa de arterias coronarias. Grandes vasos mediastínicos de trayecto normal. Dilatación del tronco de la arteria pulmonar, mide 32 mm. Calcificación parietal aórtica. Catéter venoso central derecho con extremo distal en aurícula derecha. No se observan linfonodos mediastínicos ni axilares aumentados de tamaño. Esqueleto torácico sin lesiones infiltrativas. Fractura flexocompresiva del cuerpo vertebral de T12. Cambios inflamatorios de ambos senos maxilares.

IMPRESIÓN DIAGNÓSTICA:
Examen sin evidencias de neumonía. Leve dilatación del tronco de la arteria pulmonar. Ateromatosis aortocoronaria. Fractura flexocompresiva del cuerpo vertebral de T12.